TOMOGRAFÍA COMPUTADA DE TÓRAX
HALLAZGOS: Adecuado contraste de la arteria pulmonar y sus ramas. Defectos de lleno hipodensos y dilatación de ramas pulmonares lobares derechas, con extensión a las ramas segmentarias, con mayor compromiso de la rama interlobar, compatible con trombo. El tronco arterial pulmonar mide 28 mm. Corazón de tamaño normal, no se observa derrame pericárdico. Calcificaciones en arterias coronarias. Calcificaciones parietales en la aorta torácica. No se observaron adenopatías ni derrame pleural. Ascenso del hemidiafragma izquierdo. Vía aérea principal permeable, con engrosamiento difuso de las paredes. Traqueostomía, bien posicionada. Bandas atelectásicas basales izquierdas. No se observa focos de condensación ni nódulos de carácter sospechoso. Esqueleto torácico sin lesiones destructivas. Hernia hiatal por deslizamiento. Traqueostomía, bien posicionada.
IMPRESIÓN: Tromboembolismo pulmonar de aspecto agudo lobar derecho, sin signos de sobrecarga ventricular derecha. Ateromatosis aortocoronaria. Hernia hiatal.